Informe de TC de tórax

Descripción de hallazgos:
Tráquea y bronquios principales permeables. Pulmones adecuadamente insuflados. No se observan focos de condensación. Nódulos pericisurales bilaterales, de morfología poligonales, menores de 5 mm, con aspecto de linfonodos pulmonares. No se aprecia derrame pleural ni pericárdico. Grandes vasos de calibre y trayecto conservado. No se observan linfonodos mediastínicos mayores de 10 mm. El esqueleto torácico visibles sin alteraciones destructivas ni traumáticas. Segmentos visibles del abdomen sin alteraciones.

Impresión:
Examen sin hallazgos de significado patológico.